Hallazgos: No se observa defecto de llene sugerente de trombo. Imagen sugerente de artefacto de flujo en la arteria interlobar derecha. Tronco de la arteria pulmonar de 29 mm de diámetro. Cámaras cardiacas de tamaño conservado. El resto de los grandes vasos mediastínicos de calibre normal, con ateromatosis aórtica. No se observan linfonodos mediastínicos aumentados de tamaño. Superficies pleurales y pericardio sin alteraciones. Árbol traqueo-bronquial principal permeable. Atelectasias subsegmentarias basales bilaterales. No se observan imágenes de condensación. Nódulo de 5mm en el segmento medial del LID (imagen 192). No se observan otros nódulos mayores a 4mm. Esqueleto torácico sin lesiones traumáticas ni infiltrativas evidentes.
Impresión: Sin evidencias de tromboembolía pulmonar. Nódulo pulmonar derecho de aspecto indeterminado Ateromatosis aórtica.